Hallazgos:
Árbol traqueo-bronquial principal permeable. Secreciones traqueales. Engrosamiento parietal concéntrico de la tráquea en sus tercios proximal y medio, con disminución irregular del calibre del lumen y discreto aumento de la densidad del tejido adiposo adyacente. Pulmones adecuadamente insuflados, sin imágenes de condensación ni nódulos. Las opacidades en vidrio esmerilado pulmonares izquierdas descritas en examen de julio de 2016 prácticamente han desaparecido. Leve derrame pleural derecho, de menor cuantía que en estudio previo. Derrame laminar pleural izquierdo. Pericardio sin alteraciones. Corazón aumentado de tamaño. Prótesis valvular aórtica. Ateromatosis cálcica de arterias coronarias. Calcificación del anillo mitral. Grandes vasos mediastínicos de trayecto y calibre normales. Ateromatosis aórtica y de troncos supraaórticos. Imagen lineal hipodensa en el lumen de la vena yugular derecha. No se observa linfonodos mediastínicos mayores de 10 mm. Linfonodo cervical inferior derecho de 11 mm. Esqueleto torácico sin lesiones traumáticas ni infiltrativas evidentes. Alambres de esternotomía continuos. Sonda enteral con extremo distal en estómago. Nódulo hipodenso del lóbulo tiroideo izquierdo de 7 mm. Catéter venoso yugular izquierdo con extremo distal en vena cava superior.

Impresión diagnóstica:
Engrosamiento parietal y estenosis traqueal superior, que pueden ser secundarios a intubación prolongada. Leve derrame pleural derecho, de menor cuantía que en estudio previo. Pequeño trombo en vena yugular interna derecha. Cardiomegalia. Ateromatosis aortocoronaria. Nódulo tiroideo izquierdo.